TC de tórax
Descripción de hallazgos: Traquea y bronquios principales permeables. No se identifican nódulos ni condensaciones pulmonares. Atelectasia subsegmentaria bibasales. No se aprecia derrame pleural. Corazón de tamaño normal. Pericardio sin alteraciones. Grandes vasos mediastínicos de calibre conservado, permeables. El tronco de la arteria pulmonar mide 26 mm. Placas de ateroma calcificadas en aorta torácica. Hernia hiatal por deslizamiento, con fondo gástrico intratorácico. No se identifican linfonodos mediastínicos aumentados de tamaño. No se observan lesiones óseas destructivas.
Impresión diagnóstica: Ateroesclerosis de aorta torácica. Hernia hiatal.